INFORME DE TC DE TÓRAX

HALLAZGOS:
Vía aérea principal permeable. No se identifican focos de condensación. Nódulo sólido de segmento ápico - posterior de 6 mm, (imagen 77). Nódulo sólido de 3 mm en el segmento anterior del lóbulo superior izquierdo (imagen 78). Grandes vasos mediastínicos de trayecto y calibre conservados. Corazón de tamaño normal. No se identifican linfonodos mediastínicos aumentados de tamaño. No se observa derrame pleural.

IMPRESIÓN:
Pequeños nódulos sólidos izquierdos, de naturaleza indeterminada.